HALLAZGOS: Árbol traqueo-bronquial principal permeable. Pulmones adecuadamente insuflados, con áreas de atenuación en mosaico de distribución parcheada, predominantemente en lóbulos inferiores y en língula, las cuales aumentan con espiración. Finas opacidades intersticiales de distribución central peribroncovasculares, de mayor cuantía en lóbulos superiores, língula y LID. Se han agregado algunas bronquiectasias por tracción en los lóbulos superiores. Formaciones quísticas pulmonares de distribución azarosa y de distintos tamaños, la mayor de hasta 30 mm perihiliar izquierda. Opacidad nodular de 6 mm en segmento apical del lóbulo superior derecho y nódulos pulmonares calcificados menores de 4 mm en el LSD. Superficies pleurales y pericardio sin alteraciones. Cámaras cardiacas de tamaño normal. Arteria pulmonar aumentada de calibre, mide hasta 39 mm a nivel de la bifurcación. Resto de los grandes vasos mediastínicos de calibre y trayecto normal. Placas ateromatosas calcificadas en arco aórtico y en origen de vasos supraaórticos. No se observa derrame pleural. Linfonodos mediastínicos y retrocrurales de hasta 7 mm. Espondilosis dorsal.
IMPRESIÓN: Elementos sugerentes de enfermedad pulmonar intersticial que ha progresado respecto del año 2012, y que dado la presencia de quistes y atenuación en vidrio esmerilado, se debe considerar neumonía linfocitica intersticial (LIP) dentro de otras posibilidades. En el diagnóstico diferencial se puede mencionar una neumonitis por hipersensibilidad. Dilatación de la arteria pulmonar, compatible con hipertensión pulmonar crónica. Nódulo pulmonar apical derecho, de aspecto reactivo.